Tomografía computada de tórax

Descripción de hallazgos:
Árbol tráqueo-bronquial principal permeable. Grandes vasos mediastínicos de trayecto y calibre normal. Pulmones bien insuflados, sin imágenes de condensación. Granulomas calcificados. Nódulos en los siguientes segmentos: Anterior LSD: 2 mm. Lateral lóbulo medio: 2 mm. Anteromedial LII: 2 mm Lateral LII: 3 mm. No se observa derrame pleural. No se observa linfonodos mediastínicos aumentados de tamaño. Corazón de tamaño normal.

Impresión:
Pequeños nódulos pulmonares de naturaleza indeterminada.